TC de tórax

Descripción de hallazgos:
Árbol traqueo bronquial permeable. Pulmones de volumen y arquitectura normal, no se demostró evidencia de enfermedad intersticial. No se observan imágenes de condensación. Nódulo calcificado del LII. No se observa derrame pleural. Pericardio sin alteraciones. Corazón de tamaño límite alto. Grandes vasos mediastínicos de calibre y trayecto conservado. Mínima calcificación del arco aórtico. Linfonodos calcificados del mediastino e hilio izquierdo. Esqueleto torácico sin lesiones destructivas. Hígado de bordes irregulares y aumento de los espacios intercisurales, asociado a leve hipertrofia del lóbulo caudado, corresponden a signos de daño hepático crónico. Lesiones hipodensas del lóbulo hepático izquierdo, que pueden corresponder a quistes simples. Diverticulosis de colon ascendente, sin signos de complicación.

Impresión diagnóstica:
Signos de daño hepático crónico. Diverticulosis de colon sin signos de complicación.